DESCRIPCIÓN DE HALLAZGOS:
Vía aérea central permeable. Pulmones parcialmente insuflados, presenta enfisema pulmonar, y alteración de la arquitectura caracterizado por opacidad reticular fina, bronquiectasias por tracción, y algunas áreas de panalización que se distribuyen de preferencia la periferia y las bases pulmonares. Existe aumento difuso de la densidad en vidrio esmerilado, con áreas parcheadas de mayor densidad especialmente hacia los lóbulos superiores, que probablemente reflejan focos inflamatorios. No se observan focos de franca consolidación parenquimatosa. No hay derrame pleural ni pericárdico. Corazón de tamaño normal. El tronco de arteria pulmonar mide 32 mm. Aorta torácica de calibre normal, calcificación leve de arterias coronarias. Dilatación difusa del esófago el cual presenta contenido hidroaéreo. Tiroides heterogénea, con una imagen nodular de aproximadamente 16 mm en lóbulo derecho. Linfoadenopatías mediastínicas prevasculares, paratraqueales, y subcarinales.

IMPRESIÓN DIAGNÓSTICA:
Aumento parcheada de la atenuación del parénquima pulmonar en vidrio esmerilado, compatible con antecedente de neumonía, a considerar etiología viral. Enfisema pulmonar asociado a fibrosis. Dilatación difusa del esófago, sugerente de un trastorno motor, posiblemente en contexto de colagenopatia. Adenopatías mediastínicas, probablemente en el contexto de enfermedad pulmonar intersticial. Dilatación del tronco de arteria pulmonar.